Hallazgos: Examen con aceptable opacificación de la arteria pulmonar y sus ramas. No se observan defectos de llene en el árbol arterial pulmonar compatibles con trombos. Artefactos por endurecimiento del haz en el origen de la rama de la arteria pulmonar para el segmento apical del lóbulo superior derecho. Tronco de la arteria pulmonar de diámetro normal. Cámaras cardiacas de tamaño conservado, con relación VD/VI < 1. Derrame pericárdico de leve cuantía. Grandes vasos mediastínicos de calibre normal. Aumento de tamaño de linfonodos hiliares derechos. Opacidades sugerentes de adenopatías subcarinales. Derrame pleural bilateral, de moderada cuantía a izquierda y laminar a derecha. Árbol traqueo-bronquial principal permeable. Atelectasia prácticamente completa del lóbulo inferior izquierdo.
Impresión: Examen sin evidencias de tromboembolismo pulmonar. Derrame pleura de moderada cuantía a izquierda con atelectasia prácticamente completa del lóbulo inferior izquierdo. Derrame pleural laminar a izquierda. Derrame pericárdico. Adenopatías hiliares a derecha.